Informe de TC de tórax
Hallazgos: Arbol traqueo bronquial principal permeable. Estructuras vasculares mediastínicas sin alteraciones. No se observa linfonodos mediastínicos aumentados de tamaño. Cámaras cardíacas de tamaño normal. Insuflación pulmonar adecuada. Dos pequeños nódulos pulmonares de 3 a 4 mm. de diámetro aproximadamente en el lobulo inferior izquierdo. Nódulo de 4 mm. de diámetro en el segmento anterior del lóbulo superior derecho. No se observa derrame pleural.
Impresión: Pequeños nódulos pulmonares de naturaleza indeterminada.